TOMOGRAFÍA COMPUTADA DE TÓRAX

DESCRIPCIÓN DE HALLAZGOS:
Control de tratamiento endovascular de aneurisma aortico torácico. La endoprótesis se extiende desde el cayado aortico, justo distal al origen de la arteria carótida común izquierda hasta el tercio distal de la aorta descendente intratoracica. La arteria subclavia izquierda se observa permeable asi como los restantes vasos supraaórticos. By pass carotido subclavio izquierdo permeable. Persiste hipodensidad compatible con trombo rodeando la prótesis. No se observa aumento significativo del aneurisma antes descrito, mide 70 mm de diámetro mayor trasnverso. No se observa endoleaks ni imágenes de trombos en el lumen del stent. Escasas placas ateromatosas calcificadas parietales en la aorta ascendente y arco aórtico. dilatación ectasica de la raíz aortica y de la porción tubular de la aorta, miden: Segmento Medida (mm) Anillo valvular aórtico 33 x 27 Porción sinusal 46 x 42 x 42 Unión sino-tubular 39 Aorta ascendente proximal 44 Tronco de la arteria pulmonar de 32 mm de diámetro. Corazón de tamaño aumentado. Calcificaciones del anillo valvular aortico. Linfonodos mediastínicos de tamaño normal. Superficies pleurales y pericardio sin alteraciones. Árbol traqueo-bronquial principal permeable. Pulmones sin imágenes de condensación ni nódulos mayores a 4 mm. Esqueleto torácico sin lesiones. Persiste lesión nodular sólida suprarrenal izquierda de 21 mm de diámetro y 5UH de atenuación, compatible con adenoma suprarrenal.

IMPRESIÓN DIAGNÓSTICA:
Control de aneurisma aortico tratado con endoprótesis. Dilatación de la raíz aortica y porción tubular de la aorta ascendente. Dilatación del tronco de la arteria pulmonar. Calcificaciones del anillo valvular aortico.